TC de tórax

Descripción de hallazgos:
Vía aérea principal permeable. No se observa imágenes de condensación ni nódulos pulmonares sospechosos. Moderado derrame pleural izquierdo, sin signos de organización, con atelectasia completa del lóbulo inferior ipsilateral. Bandas atelectásicas en campo pulmonar derecho. Grandes vasos mediastínicos de calibre y trayecto normales. Corazón de tamaño normal. Pericardio sin alteraciones. No se observa linfonodos mediastínicos mayores de 10 mm. Pequeños linfonodos paracardíacos derechos de 6 mm, de aspecto reactivo. Esqueleto torácico sin lesiones de aspecto infiltrativo. Catéter venoso subclavio derecho, con extremo distal en vena cava superior.

Impresión diagnóstica:
Moderado derrame pleural izquierdo.